TC de tórax
Hallazgos: El examen confirma severa calcificación y engrosamiento de los velos de la aorta. La válvula aórtica es de configuración tricúspide, pero con fusion de los velos coronarianos de modo que es funcionalmente bicuspide, con área de apertura estimada de 1 cm2. Hay una dilatación moderada de la aorta ascendente. Diámetros de la raíz aórtica: Anillo: 20 Senos de Valsalva: 32 Unión sino-tubular: 32 Aorta ascendente: 42 El arco aórtico presenta moderada calcificación al igual que la aorta descendente, no hay calcificaciones significativas en la aorta ascendente. Diámetro del arco aórtico: 2,4 cm, aorta descendente 2 cm. Arteria pulmonar de calibre normal. Corazón de tamaño conservado, no hay alteraciones pericárdicas. Arterias coronarias de origen habitual en los senos correspondientes, permeables en el segmento proximal, nótese presencia de placas calcificadas en el tercio proximal de la arteria descendente anterior. Adenopatías mediastínicas paratraqueales inferiores. Esófago torácico de características normales. Tráquea y bronquios principales permeables. Pulmones bien expandidos, presentan una atenuación no homogénea “en mosaico” lo que se asocia a la ausencia de opacidad reticular de distribución preferente periférica, no hay evidencias de panalización. Significativos cambios degenerativos disco-vertebrales de la columna dorsal, destacando anterolistesis de la segunda sobre la tercera vértebra dorsales. }
Impresión: Control pre operatorio de estenosis aórtica severa que confirma esclerosis calcificada de válvula aórtica funcionalmente bicuspide. Significativa dilatación de la aorta ascendente (diámetro máximo 42 mm). Enfermedad pulmonar intersticial, cuyo patrón sugiere descartar alveolitos alérgica intrínseca. Adenopatías mediastínicas en este mismo contexto. Cambios degenerativos de la columna dorsal, anterolistesis D2-D3.